TOMOGRAFÍA COMPUTADA DE TÓRAX

DESCRIPCIÓN DE HALLAZGOS:
Examen limitado por artefacto de movimiento, con buena opacificación de la arteria pulmonar y sus ramas principales. No se observan defectos de llene en el árbol arterial pulmonar compatibles con trombos. Tronco de la arteria pulmonar de 25 mm de diámetro. Cámaras cardiacas de tamaño conservado, con relación VD/VI menor a 1. Grandes vasos mediastínicos de calibre conservados. Como variante anatómica presenta un arco aórtico bovino. Algunas placas de ateroma calcificadas aórticas Adenopatía paraaórtica de hasta 11 mm y adenopatías axilares bilaterales, la de mayor tamaño a izquierda de 10 mm. Moderado derrame pleural derecho. No se observa derrame pleural izquierdo. Árbol traqueo-bronquial principal permeable. Pulmones poco insuflados, sin imágenes de condensación ni nódulos sospechosos. Banda atelectásica basal izquierda. Catéter de hemodiálisis derecho, con extremo distal en unión cavo atrial. En el esqueleto torácico no se observan lesiones óseas destructivas.

IMPRESIÓN:
Examen sin evidencias de tromboembolismo pulmonar. Moderado derrame pleural derecho. Adenopatías mediastínicas y axilares según lo descrito. Ateromatosis aórtica.